Tomografía computada de tórax

Hallazgos:
Tráquea y bronquios principales permeables. Engrosamiento difuso de las paredes bronquiales. Bronquiectasias cilíndricas, quísticas y varicosas perihiliares bilaterales, de predominio en el lóbulo medio y segmentos superiores de los lóbulos inferiores. Persiste patrón de atenuación en mosaico bilateral, con áreas de menor densidad y menor número de estructuras vasculares. Las densidades en esmerilado parcheadas bilaterales impresionan de leve mayor cuantía. No se observa focos de condensación. No se identifica nódulos pulmonares sospechosos. Superficies pleurales y pericardio sin alteraciones. Corazón de tamaño normal. Grandes vasos mediastínicos de trayecto y calibre normales. Ateromatosis cálcica de la aorta y de los troncos supraaórticos. Arteria bronquial derecha prominente, nace en la arteria subclavia izquierda y se dirige al lóbulo inferior derecho. Adenopatía subcarinal de 14 mm, sin cambios. Estructuras sacular paraesofágica izquierda, a nivel de la carina, con gas, descrita en examen previo. Pequeña hernia hiatal por deslizamiento. Esqueleto torácico sin lesiones traumáticas ni destructivas.

Impresión:
Bronquiectasias bilaterales. Vidrio esmerilado bilateral, que puede ser de origen inflamatorio. Adenopatía subcarinal, sin cambios. Imagen sacular paraesofágica que pudiese corresponder a un divertículo esofágico. Pequeña hernia hiatal. Ateromatosis aórtica y de troncos supraaórticos..